TC de tórax
Hallazgos: Vía aérea principal permeable. No se observa focos de condensación. Persiste a atelectasia parcial de los lóbulos inferiores, algo mayor a derecha, esta última redondeada, con incurvación de estructuras broncovasculares. También persiste atelectasia parcial del lóbulo medio. El nódulo sólido del segmento posterior de lóbulo superior derecho mide 20 mm y no presenta variaciones en sus características morfológicas ni de tamaño. Línea Algunas líneas pulmonares subpleurales bilaterales. Enfisema pulmonar centrolobulillar leve. Derrame pleural bilateral moderado a derecha, sin cambios y leve a izquierda, este último de menor cuantía. Placas pleurales calcificadas bilaterales, que comprometen pleura mediastínica y diafragmática. Vena yugular izquierda pequeña. No se visualiza la vena innominada, posiblemente por trombosis crónica. Aumento de calibre del tronco de la arteria pulmonar, mide 40 mm. La aorta ascendente también alcanza 40 mm de diámetro. Calcificaciones extensas en la pared de la aorta, troncos supraaórticos y arterias coronarias. Corazón aumentado de tamaño. Leve derrame pericárdico. No se observa adenopatías mediastínicas. Marcapasos pectoral izquierdo con electrodos con extremos en aurícula y ventrículo derechos. Disminución de altura multisegmentaria cuerpos vertebrales dorsales y acuñamiento de L1. Se han resuelto los cambios de aspecto inflamatorio de la pared torácica izquierda. Quistes hepáticos, mayor en el lóbulo derecho de 47 mm. Atrofia renal bilateral y quistes renales bilaterales.
Impresión diagnóstica: Hallazgos compatibles con enfermedad pleuropulmonar relacionada a asbesto. Nódulo pulmonar del lóbulo superior derecho, sin variaciones. Disminución del derrame pleural izquierdo. Signos de hipertensión pulmonar. Extensa ateromatosis aortocoronaria y de troncos supraaórticos. Cardiomegalia y leve derrame pericárdico.